TC de tórax

Hallazgos:
Árbol traqueo bronquial principal permeable. Han desaparecido las opacidades del LSI. Tenues y pequeñas densidades centrolobulillares bilaterales predominantes en lóbulos superiores, compatibles con bronquiolitis respiratoria asociada a tabaco. Enfisema paraseptal leve en lóbulos superiores Persiste banda atelectásica en lingula. Pulmones adecuadamente insuflados, sin imágenes de condensación ni nódulos. Superficies pleurales y pericardio sin alteraciones. Corazón de tamaño normal. Grandes vasos mediastínicos de trayecto y calibre normales. No se observan linfonodos mediastínicos aumentados de tamaño. Esqueleto torácico sin lesiones.

Impresión diagnóstica:
Resolución de opacidades de LSI. Signos sugerentes de bronquiolitis respiratoria asociada a tabaco. Enfisema paraseptal leve.